TOMOGRAFÍA COMPUTADA DE TÓRAX

HALLAZGOS:
Árbol traqueo bronquial principal permeable. Dilatación bronquial cilíndrica bilateral, con algunos nódulos calcificados y bandas pleuroparenquimatosas en el LSD, segmento superior del lóbulo inferior ipsilateral y en menor magnitud en el segmento anterior del LSI. No se observan focos de condensación, derrame pleural ni neumotórax. Opacidad nodular focal peribroncovascular de 11 mm en el segmento superior del lóbulo inferior derecho (imagen 124), no calcificada. Corazón de tamaño normal. Ateromatosis cálcica coronaria. Vasos mediastínicos y trayecto calibre normales. Calcificaciones parietales de la aorta. No se observan linfonodos mediastínicos aumentado de tamaño. Linfonodos mediastínicos e hiliares izquierdos calcificados. Esqueleto torácico sin lesiones de aspecto agresivo. Muy pequeños nódulos hipodensos tiroideos.

IMPRESIÓN:
Bronquiectasias y cambios parenquimatosos de aspecto secuelar bilaterales. Opacidad nodular focal del lóbulo inferior derecho, de naturaleza indeterminada. Ateromatosis cálcica aortocoronaria. Pequeños nódulos tiroideos.